Tomografía computada de tórax

Descripción de hallazgos:
Vía aérea principal permeable. No se observa focos de condensación. Banda parenquimatosa densa basal izquierda de aspecto residual. Pequeño nódulo de 3 mm paracisural derecho en el lóbulo medio (imagen 88). Tenues densidades reticulares periféricas en los lóbulos inferiores, inespecíficas. Grandes vasos del mediastino permeables y de calibre conservado. Prominencia algunas arterias bronquiales en el mediastino medio. Corazón de tamaño normal. Linfonodos mediastínicos de tamaño normal. Esqueleto torácico sin lesiones destructivas.

Impresión:
Pequeño nódulo pulmonar derecho de naturaleza indeterminada.